Descripción de hallazgos:
Aorta torácica de calibre y trayecto conservados en todos sus segmentos. No se observan placas ateromatosas calcificadas en las porciones visibles de la aorta. Orígenes de los grandes vasos supraaórticos, sin alteraciones. Medidas de la raíz de la aorta: Segmento Medida (mm) Anillo valvular 21 x 15 Porción sinusal 22 x 26 x 27 Unión sino-tubular 23 Aorta ascendente porcion tubular 31 Tronco de la arteria pulmonar de 21 mm de diámetro. Los ventrículos impresionan de tamaño conservado, el ventrículo izquierdo mide 43 y 18 mm en fin de diástole y sístole, respectivamente. La pared septal y lateral del VI miden 7 y 8 mm, respectivamente. Dilatación de la aurícula izquierda, mide 56 x 57 mm. La aurícula derecha mide 47 x 41 mm. Calcificaciones del anillo de la válvula mitral. El pericardio contacta la pared torácica anterior desde la séptima unión esternocondral hasta la zona subxifoidea. Linfonodos mediastínicos de tamaño normal. Superficies pleurales y pericardio sin alteraciones. Árbol traqueo-bronquial principal permeable. Pulmones sin imágenes de condensación ni nódulos mayores a 4 mm. Esqueleto torácico sin lesiones.

Impresión diagnóstica:
Dilatación auricular izquierda.